Informe de TC de tórax
Descripción de hallazgos: Árbol traqueo bronquial principal permeable. En el parénquima pulmonar se observan nódulos pulmonares no calcifidados, uno de 2 mm en el segmento anterior del lóbulo superior derecho, un nódulo cavitado de 4 mm en segmento superior del lóbulo inferior derecho, un nódulo sólido de 4 mm en el plano cisural menor, segmento anterior del lóbulo superior derecho. Hay un nódulo sólido de 2 mm en el segmento posterior basal del lóbulo inferior izquierdo. No se observa derrame pleural. En el mediastino no hay evidentes adenopatías. Grandes vasos mediastinícos de calibre y trayecto normal. Corazón de tamaño normal. Derrame pericárdico laminar. Reservorio de quimioterapia en pared torácica superior derecha, extremo distal a nivel de la vena cava superior.
Impresión: Control de Ca de colon, pequeños nódulos pulmonares, de aspecto tomográfico indeterminado, uno de ellos cavitado. Derrame pericárdico laminar.